Tomografía computada de tórax
Hallazgos: Vía aérea principal permeable. No se observan imágenes de condensación, nódulos ni derrame pleural. Superficies pleurales y pericárdicas. Corazón de tamaño normal. Grandes vasos mediastínicos de calibre y trayectos normales. El tronco de la arteria pulmonar mide 26 mm y la aorta ascendente mide 33 mm Adenopatía paratraqueal derecha de 22 x 17 mm, de estructura heterogénea con uso de contraste endovenoso. Esqueleto torácico sin alteraciones.
Impresión: Adenopatía paratraqueal derecha de aspecto secundario.